Descripción de hallazgos: Árbol traqueo-bronquial principal permeable, con cánula de traqueostomía a 70 mm de la carina. Persiste engrosamiento parietal concéntrico de la tráquea hasta 3 mm, sin cambios. No se observa imágenes de condensación ni nódulos sospechosos. Estabilidad de los nódulos calcificados en lóbulo superior derecho, benignos. Leve enfisema paraseptal y trazas de centrolobulillar de predominio en lóbulos superiores, sin cambios. Bandas atelectásicas bibasales. No se observa derrame pleural ni pericárdico. Corazón de tamaño normal. Placas calcificadas coronarias. Grandes vasos mediastínicos de trayecto y calibre normales. No se observa adenopatías mediastínicas, hiliares ni axilares. Esclerosis del tercer arco costal anterior izquierdo, sin cambios. Cambios degenerativos de la columna dorsal, con formación de puentes óseos.
Impresión diagnóstica: Examen sin evidencia de diseminación torácica. Leve enfisema pulmonar.